Informe de TC de tórax
Hallazgos: Tráquea y bronquios principales permeables. No se observa focos de condensación pulmonares ni nódulos sospechosos. Superficies pleurales sin alteraciones. Corazón de tamaño normal. Pericardio fino. Grandes vasos mediastínicos de trayecto y calibre normal. No se observan linfonodos aumentados de tamaño. Linfonodo axilar izquierdo calcificado de 4 mm. Esqueleto tóracico sin lesiones traumáticas ni destructivas.
Impresión: Estudio sin hallazgos patológicos.